Tomografía computada de tórax

Hallazgos:
Vía aérea central permeable con escaso contenido. Pulmones poco insuflados. No identifico focos de condensación ni nódulos sospechosos. Atelectasias subsegmentarias basales izquierdas. Corazón de tamaño normal. Sin derrame pericárdico Grandes vasos mediastínicos de trayecto y calibre normales Defectos de llene centrales en ramas segmentarias basales posteriores derechas y segmento apicalderecho, compatible con tromboembolismo pulmonar agudo. Ateromatosis parcialmente calcificada de la aorta. No identifico adenopatías mediastínicas ni axilares. Cambios degenerativos de lacolumna dorsal. Sin lesiones óseas de aspecto agresivo. Esofago dilatado con contenido. Gran hernia hiatal arterial cuerpo y cola del páncreas, fondo y parte del cuerpo gástrico y colon transverso. Retardo en la concentración del medio de contraste de ambos riñones.

Impresión:
Tromboembolismo pulmonar agudo de ramas segmentarias derechas. Gran hernia hiatal sin signos de complicación. Atelectasias subsegmentarias basales izquierdas.